Informe de TC de tórax

Descripción de hallazgos:
Tráquea y bronquios principales permeables. Parénquima pulmonar de volumen y arquitectura normal, no se demostró nódulos sospechosos, opacidad lineal subpleural en LM sin cambios respecto a estudio previo (imagen 65). No se demostró adenopatías mediastínicas. Corazón y vasos mediastino de calibre y trayecto normal. Superficies pleurales libres. Calcificaciones coronarias y del arco aórtico.

Impresión diagnóstica:
Sin evidencia de diseminación torácica de primario conocido.